TC de tórax
Hallazgos: Lobectomia superior izquierda. Leve engrosamiento del intersticio interlobuillar en segmentos inferiores. Bandas atelectasicas bibasales. Leve enfisema apnacinar y paraseptal bilateral, predominantemente en lóbulos inferiores. Nódulos calcificados de 5 mm en los segmentos basales lateral y posterior del LII. Mediastino desplazado a izquierda. Grandes vasos mediastínicos de calibre normal. Calcificaciones parietales aorticas y de arteria coronaria. No se observa derrame pleural. No se observa linfonodos mediastínicos aumentados de tamaño. Corazón de tamaño normal. Hernia hiatal. Filtro de vena cava bien situado.
Impresión: Leve enfisema pulmonar. Nódulos pulmonares calcificados. Ateromatosis aortica y coronaria. Hernia hiatal. Cambios posquirúrgicos.